Descripción de hallazgos:
Tráquea y bronquios principales permeables. Tubo traqueal bien posicionado. Persiste hidroneumotórax anterior derecho, con leve disminución del gas. El derrame pleural posterior y lateral derecho no ha variado significatiamente, persistiendo burbujas de gas en su espesor; ha aumentado el grosor y el realce de la pleura parietal de la región basal. Se ha instalado dos tubos de drenaje pleural a derecha, uno en la región anteromedial del espacio pleural del LSD y otro basal posterior en el lóbulo inferior derecho. Derrame pleural izquierdo de moderada cuantía, mayor que estudio previo, con densidad líquida, sin signos de complicación. Pulmones sin imágenes de condensación. Atelectasia parcial de los lóbulos inferiores y de gran parte del lóbulo medio. Engrosamiento septal liso bilateral, algo mayor a derecha. Sonda transesofágica y drenajes en mediastino inferior, sin cambios de posición. No se observa colecciones en el mediastino. Enfisema partes blandas de torácica derecha, de leve menor cuantía que en estudio previo. Corazón y vasos del mediastino sin cambios. Fractura no desplazada del quinto arco costal anterior derecho, de aspecto reciente.

Impresión:
Hidroneumotórax derecho, según lo descrito, con signos de exudado en el lóbulo inferior. Derrame pleural izquierdo de moderada cuantía, mayor que en estudio previo. Fractura costal derecha. Resto sin cambios significativos.